Informe de TC de tórax
Hallazgos: Examen técnicamente adecuado, con buena opacificación de la arteria pulmonar y sus ramas. No se observan defectos de llene endovasculares en el árbol arterial pulmonar compatibles con trombos. Tronco de la arteria pulmonar de 26 mm de diámetro. Relación VD/VI > 1. Aplanamiento del septo interventricular. La pared libre del ventrículo derecho mide hasta 3 mm. Grandes vasos mediastínicos sin alteraciones. Aorta elongada, tortuosa, sin aneurismas, signos de diseccion o hematoma. Ateroma a placas parcialmente calcificadas en el arco y segmento descendente, sin placas ulceradas. No se observan linfonodos mediastínicos aumentados de tamaño. Corazón aumentado de tamaño. Ventrículo izquierdo de tamaño conservado. Cavidades derechas levemente dilatadas, el ventrículo derecho mide hasta 52 mm y la aurícula derecha 62 x 55 mm. La aurícula izquierda también se observa marcadamente diltada, mide 73 x 62 mm. reflujo del contraste a la VCI y las venas hepáticas. Superficies pleurales y pericardio sin alteraciones. Árbol traqueo-bronquial principal permeable. Dilatación del bronquio del lóbulo superior izquierdo. Engrosamiento difuso de la pared bronquial con imágenes de impactación mucosa en el segmento basal posterior del inferior derecho y de bronquio subsegmentarios del lóbulo medio. No se observa patrón en mosaico. No se observan imágenes de condensación ni nódulos sospechosos. Atelectasias subsegementarias bilaterales. Múltiples fracturas por aplastamiento de los cuerpos vertebrales de T4 a T10 con extensos cambios degenerativos de columna dorsal. Fracturas costales consolidadas a izquierda. Bocio multinodular tiroideo con nódulos de hasta 20 mm. Incidentalmente se observan en las porciones visibles del hígado imágenes de aspecto quístico de hasta 37 mm en el lóbulo hepático izquierdo, una de ellas con tabiques en su interior y calcificaciones en su pared. La medición del calcio coronario es de 8 UA (percentil 44) debido a finas calcificaciones en la DA y CX.
Impresión: Examen sin evidencias de tromboembolismo pulmonar. Índice de Agatson de 8 UA (percentil 44), correspondiente a mínima calcificación. Cardiomegalia a expensa de cavidades derechas y aurícula izquierda. Signos de insuficiencia tricuspidea. Alteración difusa de la vía aérea de aspecto inflamatoria. Múltiples fracturas vertebrales por aplastamiento y fracturas costales antiguas. Bocio multinodular. Lesiones quísticas hepáticas.